DESCRIPCIÓN DE HALLAZGOS:
Árbol traqueo bronquial principal permeable. No se observa imágenes de condensación ni nódulos sospechosos. Atelectasias en lóbulos inferiores y la língula. Superficies pleurales sin alteraciones. Corazón de tamaño normal. Leve cantidad de líquido pericárdico. Tronco de la arteria pulmonar de calibre aumentado, mide 34 mm. Resto de grandes vasos mediastínicos de trayecto y calibre normales. Calcificaciones parietales aórticas y en arterias coronarias. Linfonodos mediastínicos paratraqueales derechos y subcarinales de hasta 8 mm. Linfonodos paracardíacos derechos de hasta 9 mm. Esqueleto torácico sin lesiones traumáticas ni destructivas.

IMPRESIÓN DIAGNÓSTICA:
Pequeñas adenopatías paracardíacas derechas. Atelectasias en lóbulos inferiores y língula. Dilatación del tronco de la arteria pulmonar. Ateromatosis aortocoronaria.